TC de tórax
Hallazgos: Artefacto de movimiento respiratorio que limita parcialmente la evaluación. Árbol traqueobronquial principal permeable. No identifico focos de condensación ni nódulos pulmonares sospechosos mayores de 5 mm. Finas bandas atelectásicas subsegmentarias basales izquierdas y del lóbulo medio. Superficie pleural y pericardio sin alteraciones. Corazón de tamaño normal. Grandes vasos mediastínicos de calibre y trayecto conservados. Placas de ateroma calcificadas en aorta, vasos coronarios y supraaórticos. No identifico linfonodos mediastínicos aumentados de tamaño. Glándula tiroides aumentada de tamaño en forma difusa. No se identifican lesiones óseas de aspecto agresivo.
Impresión: Ateromatosis cálcica aortocoronaria y de vasos supraaórticos. Bocio difuso.